Tomografía computada de tórax
Hallazgos: Las tenues opacidades nodulares visibles en estudio previo no presentan variaciones. No han aparecido nódulos pulmonares. Superficies pleurales sin alteración. En el mediastino, los grandes vasos y el corazón tienen configuración y calibre normal. Linfonodos mediastínicos sin variaciones de tamaño, todos menores de 10 mm.
Impresión: Examen sin cambios al comparar con estudios previos.